Informe de TC de tórax
Hallazgos: Grandes vasos mediastínicos de disposición y calibre normal. Placas ateromatosas aórticas parcialmente calcificadas. Cámaras cardiacas de tamaño normal. No se observan linfonodos mediastínicos mayores de 10 mm de diámetro menor. Tráquea y bronquios principales permeables. Masa redondeada en el segmento posterior del lobulo superior derecho, de contornos bien definidos, de 38 mm de diámetro, amputando un bronquio subsegmentario. Presenta intenso realce tras la administración de contraste. No ha variado de tamaño con respecto a tomografía computada previa. Nódulo de 9 mm con gruesa calcificación central en el segmento basal lateral del lóbulo inferior izquierdo. No se observa derrame pleural ni neumotórax. No se observan focos de condensación. Nódulos tiroideos hipodensos, de aproximadamente 8 y 10 mm de diámetro.
Impresión diagnóstica: Masa pulmonar derecha, hipervascularizada, estable en tamaño. Nódulo calcificado de aspecto benigno en lóbulo inferior izquierdo Ateromatosis cálcica aórtica.